Tomografía computada de tórax

Hallazgos:
Tráquea y bronquios principales permeables. Estructuras vasculares mediastínicas de trayecto y calibre normales. No se observa linfonodos mediastínicos aumentados de tamaño. Tenues opacidades en vidrio esmerilado en el vértice de ambos lóbulos superiores en situación paramediastínica, asociadas a agrupación de estructuras bronquiales levemente dilatadas, compatible con secuelas de neumonitis actínica. No se observa derrame pleural. Nódulo pulmonar lingular de 3 mm , sin cambio con respecto a examen del año 2012 (imagen 105).

Impresión:
Secuelas de neumonitis actínica en los lóbulos superiores. Pequeño nódulo pulmonar en língula que cumple con criterios de benignidad (estable desde el año 2012).